Descripción de hallazgos: Presencia de abundantes artefactos de movimiento e hipoinsuflación, lo que dificulta la correcta interpretación del examen. Árbol tráqueo-bronquial permeable. Opacidades bibasales predominando vidrio esmerilado, que podría estar en el contexto de hipoventilación, asociado a atelectasia pasiva basal posterior bilateral. Nódulo sólido de 3 mm ubicado en LSD. Corazón aumentado de tamaño. Mínimo derrame pericárdico. Vasos mediastínicos de trayecto y calibre normales, permeables. Calcificación de las coronarias. Pequeña hernia hiatal por deslizamiento. No se observa derrame pleural. Esqueleto torácico sin lesiones destructivas. Incidentalmente se observa aumento de la atenuación del tejido adiposo perirrenal izquierdo sugerente de proceso inflamatorio.
Impresión: Nódulo pulmonar de aspecto indeterminado. Pequeña hernia hiatal por deslizamiento. Cambios inflamatorios peri renales a izquierda. Ateromatosis coronaria.